Tomografía computada de tórax
Antecedentes: Neoplasia renal.
Hallazgos: Tráquea y bronquios permeables. No se observan focos de condensación o nódulos sospechosos. Opacidad lineal peribronquial en el segmento anterior del lóbulo superior derecho y segmento apicoposterior izquierdo, de aspecto residual. No se observa derrame o engrosamiento pleural. Aorta torácica y arteria pulmonar de calibre conservado. Placas de ateroma en la pared aórtica y en arterias coronarias. Corazón de tamaño normal. No se observan adenopatías hiliares o mediastínicas. Linfonodos cervicales inferiores y axilares normales. Bocio difuso. Estructura ósea sin lesiones destructivas o infiltrativas.
Impresión: Examen sin hallazgos sugerentes de diseminación en el tórax.